Informe de TC de tórax

Descripción de hallazgos:
Tráquea y bronquios principales permeables. No se observa dilatación bronquial. Pequeños nódulos menores de 3 mm, dos de ellos ubicados en el lóbulo superior derecho y otros dos en el lóbulo inferior izquierdo. No se observan focos de condensación ni signos de enfermedad intersticial. Grandes vasos de configuración y calibre normal. Corazón de tamaño normal. No se observa derrame pericárdico. Linfonodos hiliares y mediastínicos de tamaño conservado.

Impresión:
Pequeños nódulos pulmonares de aspecto tomográfico indeterminado.